Tomografía computada de tórax
Descripción de hallazgos: Árbol traqueo-bronquial principal permeable. Nódulos pulmonares sólidos bilaterales de distribución al azar (imágenes 40, 44, 51, 62, 80, 94, 95), el mayor de 24 mm en el segmento posterior del lóbulo superior derecho. No se observa focos de condensación. Moderado enfisema paraseptal y centrolobulillar bilateral. Corazón de tamaño normal. Grandes vasos mediastínicos de calibre normal. Aorta y arterias coronarias con placas calcificadas. Algunos linfonodos mediastínicos bilaterales, el mayor paratraqueal inferior derecho, mide 12mm. Linfonodos hiliares derechos de hasta 7 mm. Aplastamientos vertebrales múltiples en columna dorsal media y gas intravertebral en T9. Secuelas de fracturas costales bilaterales.
Impresión: Nódulos pulmonares bilaterales de aspecto neoplásico, el de mayor tamaño pudiera corresponder a lesión primaria. Adenopatías mediastínicas e hiliares derechas. Enfisema pulmonar. Ateromatosis aórtica y coronaria. .